Informe de TC de tórax

Descripción de hallazgos:
Árbol tráqueo-bronquial principal permeable. Grandes vasos mediastínicos de trayecto y calibre normal. Vía venosa subclavia derecha con extremo distal en vena cava superior. Múltiples focos de relleno alveolar bilaterales, que han aumentado en número y extensión respecto a examen previo, agregándose compromiso de lóbulos inferiores y atelectasia global del lóbulo inferior izquierdo. En el espesor de todos ellos se observan áreas hipodensas sugerentes de abscedación. Extenso derrame pleural izquierdo posterior de aspecto loculado, asociado a bolsillo paramediastínico anterior. Leve derrame pleural a derecha. Adenopatías mediastínicas paratraqueales bilaterales, que han disminuido de tamaño respecto a control previo. . Corazón de tamaño normal. Placas de ateroma mixtas en aorta y arterias coronarias. Hepatoesplenomegalia.

Impresión diagnóstica:
Múltiples focos de relleno alveolar bilaterales que han aumentado respecto a examen previo. Derrame pleural bilateral loculado a izquierda.